Tomografía computada de tórax

Hallazgos:
Árbol traqueo-bronquial principal permeable. Múltiples nódulos y masas pulmonares bilaterales, la mayor de 50 mm localizada en el segmento apical del LSD, posiblemente correspondiente al tumor primario. Áreas de engrosamiento septal de contorno nodular en ambos pulmones. Foco de condensación en el segmento anterior del LSD. Moderado-severo derrame pleural izquierdo con atelectasia parcial del lóbulo inferior. Se observan áreas de engrosamiento de la pleura parietal en el receso costo-frénico posterior izquierdo. No se observa derrame pleural derecho. Corazón de tamaño normal. Grandes vasos mediastínicos de trayecto y calibre normales. Adenopatía paratraqueal inferior derecha de 12 mm. Lesiones óseas líticas con aspecto de implantes secundarios en el esqueleto axial, cintura escapular y costal. Presencia de cemento a nivel de cuerpos vertebrales dorsales bajos y lumbares altos. Lesión focal hepática hipodensa de 26 mm en el segmento II. Nefrostomía percutanea izquierda.

Impresión:
Ca. pulmonar metastásico, con evidencias de diseminación pulmonar extensa, ósea y hepática, Moderado-severo derrame pleural izquierdo con áreas de engrosamiento de la pleura parietal, compatible con derrame neoplásico. Adenopatía paratraquel inferior derecha.